Tomografía computada de tórax
Antecedentes: Sepsis sin foco, neutropenia febril, leucemia linfática aguda. Se compara con examen del 6 de octubre de 2017.
Hallazgos: Examen limitado por artefacto de movimiento respiratorio. Tráquea y bronquios fuentes permeables. Oclusión del bronquio para el lóbulo inferior izquierdo por contenido hipodenso. Los focos de relleno alveolar descritos en el examen previo actualmente corresponden a atelectasia casi completa del lóbulo inferior izquierdo y de gran parte del lóbulo inferior derecho. Nódulo subpleural de 10 mm lingular. Derrame pleural moderado a derecha y leve a izquierda, sin signos de complicación, de discreta menor cuantía. Grandes vasos mediastínicos permeables y de calibre conservado. Corazón levemente aumentado de tamaño. Leve derrame pericárdico. Catéter yugular derecho con extremo distal en vena cava superior y catéter subclavio derecho con extremo distal en aurícula derecha. No se observa adenopatías mediastínicas. Sonda enteral avanzada a abdomen. Esqueleto torácico sin lesiones infiltrativas.
Impresión diagnóstica: Derrame pleural bilateral mayor a derecha. Atelectasia lobar inferior izquierda con signos de obstrucción bronquial por secreciones. Atelectasia parcial del lóbulo inferior derecho. Nódulo lingular de naturaleza indeterminada. Leve derrame pericárdico.